Informe de TC de tórax

Hallazgos:
Cambios postquirúrgicos de reemplazo valvular aórtico y de aorta ascendente. Adecuada apertura y cierre valvular aórtico protésico, sin evidencia de complicación. No se identifica colecciones paravalvulares. Aorta ascendente de calibre normal, permeable. El arco distal - istmo de calibre normal, elongada, con morfología de pseudocoartación aórtica. No se observa dilatación de arterias mamarias ni colaterales sistémicas de importancia. Troncos supraaórticos permeables y de calibre conservado, con algunas placas de ateroma hipodensas en el origen de la AC común izquierda, no significativas. Aorta torácica descendente de calibre normal. No se identifica flap de disección ni hematomas parietales. En área fibrosa mitroaórtica medio-posterior se identifica pequeño defecto de 5 x 7 mm, que evidencia abombamiento sistólico hacia aurícula izquierda. Leve engrosamiento del velo anterior mitral, con menor apertura sistólica y prolapso del segmento A2. Corazón con dilatación de cavidades izquierdas, especialmente de la aurícula que tiene un área en 4 cámaras en sístole de 27 cm². Grosor miocárdico septal cosnervado. Discinesia septal en tercios basal y medio del VI. Cambios postquirúrgicos de revascularización miocárdica, con injertos permeables. No se observa derrame pericárdico. Tráquea y bronquios de calibre normal, permeables. Engrosamiento del intersticio axial y periférico, asociado a opacidades en vidrio esmerilado. No se identifica áreas de condensación ni nódulos pulmonares de carácter sospechoso. Bandas atelectásicas en el pulmón izquierdo. Derrame pleural laminar bilateral, algo mayor a derecha. Arteria pulmonar de calibre normal, sin trombos en sus ramas principales. Linfonodos mediastínicos e hiliares levemente aumentados de tamaño. No se observa colecciones líquidas en mediastino. Leve aumento de densidad del tejido adiposo del mediastino anterior, concordante con cambios postquirúrgicos. Cerclaje esternales alineados y continuos. Electrodos epicárdicos. Glándula tiroides heterogénea. No se identifica lesiones óseas destructivas. Pequeñas costillas cervicales bilaterales.

Impresión diagnóstica:
Prolapso mitral y defecto en septo fibroso mitroaórtico, sugerente de rotura, de acuerdo a antecedentes clínicos. Leve dilatación ventricular y auricular izquierdas. Signos de congestión pulmonar.